Informe de TC de tórax
Hallazgos: Tubo traqueal bien situado. Moderada distensión del caf del tubo traqueal. Moderado a severo enfisema pulmonar centrolobulillar y paraseptal con bulas de hasta 5.9 cm. de diámetro. Cambios cicatriciales en ambos lóbulos superiores, central a derecha y algo más periférico en ápico posterior izquierdo . No se observan nódulos sospechosos. Focos de ocupación del espacio aéreo basal posterior bilateral. No se observa derrame pleural. Grandes vasos del mediastino de calibre conservado. Placas de calcio en la pared aórtica y en arterias coronarias. Corazón dentro de límites normales. Electrodo marcapaso con extremo en ventrículo derecho. No se observan linfonodos hiliares o mediastínicos aumentados de tamaño. No se observan lesiones óseas destructivas.
Impresión: Enfisema pulmonar moderado-severo. Cambios cicatriciales apicales bilaterales. Focos de ocupación del espacio aéreo basal posterior que puede corresponder solo a atelectasia. No se puede descartar un compromiso infeccioso sobreagregado. Arterio-esclerosis aórtica y coronaria.